TC de tórax
Hallazgos: Árbol tráqueo-bronquial principal de calibre normal y permeable. Aumento del diámetro del mediastino determinado por múltiples adenopatías que se extienden desde las cadenas yugulares cervicales bilateral, mayor a izquierda hasta los grupos del mediastino anterior y medio principalmente que determinan un conglomerado a nivel prevascular y parahiliar derecho. Pulmones bien insuflados, sin condensación. Algunas áreas en vidrio esmerilado y engrosamiento reticular a nivel para cisural oblicuo en segmento lateral del lóbulo medio que impresiona en contexto de masa parahiliar derecha No hay derrame pleural ni neumotórax. Aorta toráxica, troncos arteriales supra aorticos y arteria pulmonar de calibre normales y permeables. Corazón de tamaño normal, sin derrame pericardico.
Impresión: Extenso conglomerado de adenopatias mediastínicas que impresionan estar en contexto de síndrome linfoproliferativo.